Tomografía computada de tórax
Hallazgos: Enfisema de partes blandas cervicales anteriores y mediastino anterior-superior con burbujas de aire peritraqueales y esofágicas, no observándose discontinuidad parietal de traquea o esofago. Leve aumento de atenuación del tejido adiposo cervical y mediastìnico, sin evidenciar colecciones. Árbol traqueo-bronquial principal permeable. Atelectasias subsegmentarias basales izquierdas. Tenue aumento de la densidad en vidrio esmerilado en base derecha. No se observan imágenes de condensación ni nódulos. Superficies pleurales y pericardio sin alteraciones. Corazón de tamaño normal. Grandes vasos mediastínicos de trayecto y calibre normales. No se observan linfonodos mediastínicos aumentados de tamaño. Esqueleto torácico sin lesiones.
Impresión diagnóstica: Enfisema de partes blandas y edema en las regiones cervical anterior y mediastino superior, sin demostrar colecciones.